INFORME DE TC DE TÓRAX
HALLAZGOS: Árbol traqueobronquial principal permeable. Pulmones adecuadamente insuflados, sin imágenes de condensación ni nódulos. Superficies pleurales y pericardio sin alteraciones. Corazón de tamaño normal. Grandes vasos mediastínicos de trayecto y calibre normales, con algunas placas calcificadas en arco aórtico y vasos supraaórticos. No se observan linfonodos mediastínicos aumentados de tamaño. Espondilosis dorsal.
IMPRESIÓN: Ateromatosis de aorta y vasos supraaórticos.